Informe de TC de tórax
Hallazgos: Examen técnicamente adecuado, con buena opacificación de la arteria pulmonar y sus ramas. No se observan defectos de llene en el árbol arterial pulmonar compatibles con trombos. Tronco de la arteria pulmonar de 32 mm de diámetro. Corazón de tamaño aumentado, con dilatación auricular derecha y relación VD/VI < 1. Signos de tenue esclerosis cálcica de planos de la válvula aórtica. Leve cantidad de líquido pericárdico. Grandes vasos mediastínicos de trayecto conservado. Escasas placas de ateroma calcificado que compromete en la aorta torácica y nacimiento de arterias supra aórticas. Ateromatosis de arteria coronaria izquierda y sus ramas. No se observan linfonodos mediastínicos aumentados de tamaño. Superficies pleurales y pericardio sin alteraciones. Árbol traqueo-bronquial principal permeable. Focos de condensación en el lóbulo superior derecho, segmento apical y posterior del inferior del mismo lado y algunos focos en el lóbulo medio. Atelectasia subsegmentaria del lóbulo inferior izquierdo. Tenue engrosamiento septal liso de predominio en lóbulo superior izquierdo, sugerente de congestión pulmonar. No se observan nódulos sospechosos mayores a 6 mm. Leve derrame de pleural bilateral. Esqueleto torácico sin lesiones.
Impresión: Examen sin evidencias de tromboembolismo pulmonar. Condensación pulmonar derecha que compromete el lóbulo superior, segmento apical y posterior del inferior y lóbulo medio. Atelectasia subsegmentaria del lóbulo inferior izquierdo. Signos de congestión pulmonar. Leve derrame pleural bilateral y pericárdico. Signos de hipertensión pulmonar. Ateromatosis de la aorta, arteria coronaria izquierda y origen de arterias supra aórticas.